Tomografía computada de tórax
Hallazgos: Se observa defecto de llene endovascular compatible con trombo a nivel de la rama para el segmento basal lateral del lóbulo inferior derecho Tronco de la arteria pulmonar de 37 mm de diámetro. Relación VD/VI < 1. Múltiples adenopatías mediastínicas, paratraqueales, prevasculares, la mayor de ellas de 13 mm en su eje menor. Corazón de tamaño aumentado, se observa reflujo del medio de contraste hacia las venas hepáticas. Superficies pleurales y pericardio sin alteraciones. Árbol traqueo-bronquial principal permeable. Pulmones hipoinsuflados, con artefactos de movimiento. Esqueleto torácico sin lesiones. Nódulos sólidos en los segmentos apicoposterior del LSI de 2 mm, de 5 mm en el segmento lateral del lóbulo medio, de 4 mm en el segmento apical del LSD, nódulo de 25 mm en el segmento basal anteromedial del LII.
Impresión: Estudio compatible con tromboembolismo pulmonar según lo descrito Signos de hipertensión pulmonar Cardiomegalia, signos de insuficiencia cardiaca. Nódulos pulmonares de naturaleza indeterminada, el mayor de ellos de 25 mm en el segmento basal anteromedial del lóbulo inferior izquierdo, Adenopatías mediastínicas.